Hallazgos:
Árbol tráqueo-bronquial principal permeable. Se observan micronódulos perilinfáticos bilaterales de distribución sublpleural, peribroncovascular y septal, con predominio en lóbulos superiores, algunos conglomerados que forman nódulos de mayor tamaño y de morfología irregular. Nódulo solido de 6 mm de diámetro en segmento apicoposterior, impresiona corresponder también a una confluencia de micronódulos. Engrosamiento septal liso bibasal escaso y algunas bandas atelectásicas. Derrame pleural leve basal derecho y mínimo basal izquierdo, sin signos de loculación, con densidad en rango líquido. Corazón de tamaño normal. No se observa derrame pericárdico. Grandes vasos mediastínicos de trayecto conservado. Estenosis corta e irregular en arteria principal para el lóbulo medio, arteria para el lóbulo inferior derecho de región y segmentarias en este región proximal que están relacionadas con la presencia adenopatías hiliares y interlobares en esta misma localización. En el hilio izquierdo también se observan adenopatías, sin embargo no hay estenosis. Aorta con múltiples placas ateroescleróticas, algunas gruesas y de morfología irregular. Adenopatías mediastínicas múltiples, paratraqueal inferiores, hiliares bilaterales y paraesofágicas múltiples, la de mayor tamaño retrocrural derecha de 24 mm de diámetro. Se observa masa adenopatía axilar izquierda de 90 x 60 mm de diámetro, asociado a múltiples adenopatías adyacentes. También se observan adenopatías axilares derechas, de menor tamaño. Esqueleto torácico sin lesiones agresivas ni traumáticas.

Impresión:
Múltiples adenopatías mediastínicas, paraesofágicas y axilares concordantes con proceso linfoproliferativo. Adenopatías axilares bilaterales y masa adenopática axilar izquierda. Estenosis de arterias pulmonares lobares derechas en probable contexto de mediastinitis fibrosante. Patrón micronodular perilinfático con algunas conglomeraciones nodulares, compatible con silicosis complicada con fibrosis masiva progresiva inicial. Derrame pleural bibasal, leve a derecha y escaso a izquierda. Ateromatosis aórtica.